TC de tórax
Descripción de hallazgos: Se obtiene adecuada opacificación de la arteria pulmonar y de sus ramas subsegmentarias, sin evidenciarse defectos de llenamiento ni imágenes luminales sugerentes de trombo. Tronco de la arteria pulmonar de 3.9 mm. Aumento de tamaño del ventrículo izquierdo.Ventrículo derecho de tamaño normal. Calcificaciones en el plano valvular aórtico. No se observa derrame pericárdico. Aorta torácica elongada, con calcificaciones parietales y aumentada de calibre, midiendo hasta 5.5 cms en su porción proximal, sin signos de disección o hematoma mural. Árbol tráqueo-bronquial principal permeable. Pulmones regularmente insuflados, sin focos de condensación. Aumento de la densidad en vidrio esmerilado y septos engrosados en forma bilateral hacia las bases, que pudieran ser por congestión pulmonar. Nódulo pulmonar subpleural de 3 mm en el segmento lateral del lóbulo medio. Engrosamiento pleural posterior izquierdo. No se observa derrame pleural. Linfonodos prevasculares, pretraqueales y en ventana aortopulmonar de hasta 12 mm de diámetro menor.
Impresión diagnóstica: Examen negativo para TEP. Dilatación aortica, con predominio de su porción ascendente. Pequeño nódulo pulmonar en el lóbulo medio de naturaleza indeterminada.